TC de tórax

Descripción de hallazgos:
Examen técnicamente adecuado, con buena opacificación de la arteria pulmonar y sus ramas. No se observan defectos de llene en el árbol arterial pulmonar compatibles con trombos. Tronco de la arteria pulmonar de 30 mm de diámetro. Cámaras cardiacas de tamaño conservado, con relación VD/VI < 1. Grandes vasos mediastínicos sin alteraciones. Árbol tráqueo-bronquial principal permeable. Gran cavidad hidroaérea del hemitórax izquierdo secundario a neumonectomía con un muñón bronquial de 20mm de la carina. El mediastino se encuentra desplazado hacia posterior y derecha, asociado a importante enfisema subcutáneo dorsal y de la pared anterolateral izquierda, con moderado neumomediastino. Tubo pleural que ingresa por el quinto espacio intercostal izquierdo con su extremo en el tercio superior del hemitórax. No se observan linfonodos mediastínicos aumentados de tamaño. Fractura del quinto arco costal izquierdo, mínimamente desplazada. Fractura del séptimo arco costal izquierdo.

Impresión:
Examen sin evidencias de tromboembolismo pulmonar. Signos de sobre carga derecha, con aumento de neumotórax y neumomediastino respecto de estudio previo. Severo hidroneumotórax izquierda.